Informe de TC de tórax
Hallazgos: Árbol tráqueo-bronquial principal permeable. Pulmones bien insuflados. Extenso enfisema centrolobulillar y paraseptal asociado a densidades reticulares adyacente , de predominio en ambos LS. Bulas apicales subpleurales bilaterales. Opacidades reticulares, tenue vidrio esmerilado y bronquiectasias por tracción subpleurales y periféricos de predominio en lóbulos inferiores, con respeto de los angulos costofrenicos y sin panal. No se observa derrame pleural. Linfonodos mediastínicos, el mayor de ellos en la ventana aorto pulmonar, mide hasta 10 mm. Corazón de tamaño normal. Grandes vasos mediastínicos de trayecto y calibre normal.
Impresión: Enfisema centrolobulillar y paraseptal moderado, asociado a densidades reticulares, lo cual es sugerente de bronquiolitis respiratoria asociada a fibrosis, entidad vinculada al habito tabaquico.